TC de tórax
Hallazgos: Árbol traqueo-bronquial principal permeable. Se identifica nódulos en vidrio esmerilado centrolobulillares, difusos, bilaterales y de predominio de los dos tercios superiores de ambos campos pulmonares, asociado a un patrón de atenuación en mosaico bilateral con cierto respeto de los bases y engrosamiento septal periférico. No se identifican imágenes de condensación ni derrame pleural. Corazón de tamaño normal. Pericardio sin alteraciones Grandes vasos mediastínicos de trayecto y calibre normales. No se observan linfonodos mediastínicos aumentados de tamaño. Esqueleto torácico sin lesiones.
Impresión diagnóstica: Los hallazgos descritos en el parénquima pulmonar pueden corresponder a proceso infeccioso-inflamatorio o a Enfermedad pulmonar difusa con patrón inconsistente con UIP. Por sus características, entre los diagnósticos diferenciales considerar neumonitis por hipersensibilidad